Tomografía computada de tórax

Descripción de hallazgos:
Tráquea y bronquios principales permeables. Opacidades parcheadas en vidrio esmerilado bilaterales, centrales y periféricas, de predominio en los lóbulos superiores, algo menos confluentes. No se observa aumento de grosor del intersticio axial y solo discreto engrosamiento septal liso bilateral. Ha aparecido discreta dilatación de estructuras bronquiales. Derrame pleural bilateral de moderada cuantía mayor a derecha. Grandes vasos mediastínicos de trayecto normal. El tronco de la arteria pulmonar mide 32 mm, sin cambios. Ateromatosis aorto coronaria y de vasos supraaórticos. No se observa linfonodos mediastínicos aumentados de tamaño. Leve cantidad de líquido peritoneal. Dispositivo marcapasos a izquierda con electrodos con extremos distales en aurícula derecha VD. Catéter de hemodiálisis a derecha con extremo distal en aurícula derecha.

Impresión:
Compromiso pulmonar difuso con patrón en vidrio esmerilado. En el diagnóstico diferencial es amplio: considerar edema pulmonar cardiogénico, toxicidad a drogas, hemorragia e infección por germen oportunista. La ausencia de engrosamiento intersticial y la distribución predominante en lobulos superiores y no gravitatorio dependiente hace menos probable el edema pulmonar cardiogénico.